TC de tórax
Hallazgos: Árbol tráqueo-bronquial principal permeable. Grandes vasos mediastínicos de trayecto y calibre normales. Pulmones bien insuflados. Se observa un patrón micronodular con predominio en lóbulos superiores, asociado a escasos elementos subpleurales bilaterales. Se observan algunos nódulos calcificados, el mayor de 4 mm en segmento posterior de LID, benignos. No se observa derrame pleural. No se observa linfonodos mediastínicos aumentados de tamaño. Algunos linfonodos se encuentran calcificados. Corazón de tamaño normal. Válvula aórtica protésica. Cables de desfibrilación externa y suturas esternales metálicas. Placas cálcicas parietales en arco aórtico. Bocio multinodular con prolongación hacia mediastino superior.
Impresión: Los hallazgos descritos son compatibles con neumoconiosis. Bocio multinodular endotorácico. Prótesis valvular aórtica.